Tomografía computada de tórax
Hallazgos: Árbol traqueo bronquial principal permeable. Pulmones adecuadamente insuflados. No se observan focos de condensación. Pequeños nódulos calcificados de hasta 7 mm de aspecto benigno. Nódulo sólido de 5 mm en el segmento anterior del LSD de naturaleza indeterminada. Se observa además algunas opacidades en vidrio esmerilado y áreas de retículo intralobulillar asociado a bronquiolectasias por tracción en la periferia del LM y segmento superior del LII. Imágenes aisladas de enfisema centrolobulillar en lóbulo superior izquierdo. No se observa derrame pleural ni neumotórax. Grandes vasos mediastínicos de calibre normal. Se observa origen de la arteria carótida izquierda desde el tronco braquiocefalico. Placas ateromatosas cálcicas en arco aórtico. Corazón de tamaño normal. No se observa derrame pericárdico. No se observan linfonodos aumentados de tamaño. Esqueleto torácico sin lesiones.
Impresión: Nódulo sólido en LSD de naturaleza indeterminada. Focos de fibrosis cortical inespecífica en LM y LII. Mínimo enfisema pulmonar. Ateromatosis cálcica de la aorta.